Tomografía computada de tórax

Hallazgos:
Árbol traqueo-bronquial principal permeable. Pulmones sin imágenes de condensación ni nódulos mayores de 5 mm. Banda parenquimatosa de aspecto cicatricial basal anterior del lóbulo inferior derecho. Superficies pleurales y pericárdica sin alteraciones. Corazón de tamaño normal. Grandes vasos mediastínicos de trayecto y calibre normales. Placas de ateroma parcialmente calcificadas en el arco aórtico y aorta descendente. No se observa linfonodos mediastínicos aumentados de tamaño. Linfonodos hiliares bilaterales menores de 5 mm. Esqueleto torácico sin lesiones traumáticas ni infiltrativas evidentes. Pequeño hemangioma del cuerpo vertebral T12. Reservorio de quimioterapia pectoral derecho, con catéter con extremo distal en vena cava superior.

Impresión:
Examen sin evidencias de diseminación torácica. Ateromatosis aórtica.